Informe de TC de tórax

Descripción de hallazgos:
Se observan trombos multisegmentarios, que comprometen los segmentos basal posterior y basal lateral del LID, el segmento lingular superior y los segmentos superior, basal anteromedial y basal lateral del LII. Tronco de la arteria pulmonar de 24 mm de diámetro. Relación VD/VI < 1. Ambos valores en rango normal. Grandes vasos mediastínicos sin alteraciones. Calcificaciones parietales a nivel aórtico. No se observan linfonodos mediastínicos aumentados de tamaño. Corazón de tamaño normal. Superficies pleurales y pericardio sin alteraciones. Árbol traqueo-bronquial principal permeable, con tubo endotraqueal bien situado. Algunas opacidades parchadas, periféricas, con base pleural, de predomino a izquierda, que en el contexto del paciente pueden corresponder a infartos. Atelectasias basales posteriores bilaterales. Esqueleto torácico sin lesiones. Hígado de densidad disminuida. Vía biliar extrahepática dilatada hasta 14 mm, a nivel del colédoco, sin factor obstructivo evidente. Bazo de pequeño tamaño, mide 56 mm de diámetro mayor, con una lesión redondeada, de aspecto quístico de 10 mm.

Impresión diagnóstica:
Tromboembolismo pulmonar multisegmentario, sin signos de sobrecarga ventricular, con opacidades periféricas parchadas a izquierda, que dado el contexto de la paciente pueden corresponder a infartos. Ateromatosis aórtica. Dilatación de la vía biliar extrahepática, sin factor obstructivo evidente. Lesión focal esplénica, de aspecto quístico.